TC DE TÓRAX

DESCRIPCIÓN DE HALLAZGOS:
Síndrome febril sin foco, trauma raquimedular. Hallazgos. Vía aérea principal permeable. No se observa focos de condensación ni nódulos pulmonares. Atelectasias en banda en los lóbulos inferiores. Líquido pleural laminar derecho. Grandes vasos mediastínicos permeables y de calibre normal. Corazón de tamaño normal, no se observa derrame pericárdico. Catéter epicutáneo derecho con extremo distal insinuado en vena cava inferior. No se observaron adenopatías. Fractura conminuta de los elementos posteriores de T1 y T2, así como del cuerpo vertebral de T1 y tercio medial de la clavícula derecha. Fractura de rasgo transverso del cuerpo vertebral T1. Imagen metálica (bala) en las partes blandas cervicales inferiores derechas, lateral a la vena yugular interna y por sobre la vena subclavia.

IMPRESIÓN:
Fracturas vertebrales dorsales superiores y de clavícula derecha, según lo descrito. Cuerpo extraño metálico en las partes blandas de la región cervical inferior derecha. Derrame pleural laminar derecho.